TC de tórax
Hallazgos: Traquea y bronquios permeables, de calibre normal. Parénquima pulmonar de estructura conservada, sin focos de condensación o nódulos mayores de 3 mm. No se observa derrame o engrosamiento pleural. Grandes vasos de trayecto y calibre conservado. Corazón de tamaño normal. Pericardio sin alteraciones. Linfonodos hiliares y mediastínicos normales. En la pared torácica no se observan procesos expansivos ni colecciones. El apéndice cifoides levemente prominente hacia anterior.
Impresión diagnóstica: Examen sin hallazgos significativos.